TC de tórax

Hallazgos:
En el territorio vascular pulmonar no se observan defectos de llene que sugieran tromboembolismo. El tronco de la arteria pulmonar es de calibre normal y la relación ventrículo derecho-ventrículo izquierdo es menor de uno. Tráquea y bronquios principales permeables. Leve derrame pleural derecho asociado a condensación atelectásica en el lóbulo inferior. Bandas atelectásicas basales izquierdas. No se observan linfonodos mediastínicos aumentados de tamaño.

Impresión diagnóstica:
Examen negativo para tromboembolismo pulmonar. Leve derrame pleural derecho asociado a condensación atelectásica.